Hallazgos:
Árbol traqueo-bronquial principal permeable. Pulmones adecuadamente insuflados, parénquima pulmonar de volumen y arquitectura normales, sin evidencia de enfermedad pulmonar intersticial. Nódulos en vidrio esmerilado puro de 3 y 4 mm en el lóbulo superior izquierdo (imagen 90, 133). Superficies pleurales y pericardio sin alteraciones. Corazón de tamaño normal. Grandes vasos mediastínicos de trayecto y calibre normales. Se observa calcificaciones en arco aórtico, aorta descendente, vena cava superior y arteria pulmonar derecha, no oclusiva. No se observan linfonodos mediastínicos aumentados de tamaño. Esqueleto torácico sin lesiones. Imagen hiperdensa intra vesicular que mide aproximadamente 23 mm. Discontinuidad diafragmática posterior del bilateral con escasa protrusión de tejido adiposo sin signos de complicación. Espondilosis C6-C7. Costilla cervical bilateral, fusionadas con las primeras costillas.

Impresión:
Pequeños nódulos pulmonares subsólidos, eventualmente controlar. Ateromatosis vascular. Colelitiasis. Espondilosis cervical baja.